HALLAZGOS:
Significativa disminución de tamaño de la adenopatia hiliar superior derecho (media 2,6 cm y actualmente mide 1,7), de modo que el lumen del bronquio del lóbulo superior derecho se ha repermeabilizado y la impactación mucosa de los bronquios hacia distal se ha resuelto casi completamente. La adenopatia hiliar derecha inferior que obliteraba el bronquio intermedio y bronquio lobar inferior derecho practicamente ha desaparecido (media 2 cm y actualmente mide 5 mm), con recuperación de la permeabilidad de los bronquios antes mencionados. Grandes vasos mediastínicos de trayecto y calibre normal. Pulmones bien insuflados, sin sombras de condensación ni nódulos. No se observa derrame pleural. No se observa linfonodos mediastínicos aumentados de tamaño. Corazón de tamaño normal.

IMPRESIÓN DIAGNÓSTICA:
Control Ca ovario, con disminución de las adenopatías hiliares y resolución de la obstrucción secundaria del árbol bronquial.